INFORME DE TC DE TÓRAX

HALLAZGOS:
Árbol tráqueo-bronquial principal permeable. Bronquiectasias y bronquioectasias bibasales y leve engrosamiento parietal bronquial difuso. Grandes vasos mediastínicos de trayecto y calibre normal. Tronco de la arteria pulmonar mide 29 mm. Placas ateromatosas cálcicas en la aorta y supraaórticos. No se observa imágenes de condensación. Nódulo pulmonar solido de 4 mm en el segmento apicoposterior del lóbulo superior izquierdo (imagen 69), sin cambios y otro en vidrio esmerilado de 3 mm en el segmento posterior del LSI (imagen 132). Tenue patrón de atenuación en mosaico pulmonar bilateral con algunas zonas hipodensas presentan menor densidad vascular. Finas bandas atelectásicas basales. No se observa derrame pleural. No se observa linfonodos mediastínicos aumentados de tamaño. Corazón de tamaño normal. Sin derrame pericardico. Calcificaciones en arterias coronarias. Hernia hiatal por deslizamiento. Alteración de la densidad ósea, destacando pequeñas imágenes hipodensas mal definidas en los cuerpos vertebrales, inespecíficas. Tiroides aumentada de tamaño, con pequeños nódulos bilaterales.

IMPRESIÓN:
Nódulo pulmonar izquierdo de naturaleza indeterminada, sin cambios. Ateromatosis aortocoronaria. Bocio nodular. Imágenes hipodensas óseas en columna vertebral, inespecíficas. Bronquiectasias bibasales y algunos signos de bronquiolitis constrictiva. Hernia hiatal.